TC de tórax
Antecedentes: Paciente con antecedente de TBC y bronquiectasias consulta por hemoptisis y dolor torácico. Se dispone estudio previo, el último de abril de este año. Impresión: Examen técnicamente adecuado, con buena opacificación de la arteria pulmonar y sus ramas. No se observan defectos de llene en el árbol arterial pulmonar compatibles con trombos. Tronco de la arteria pulmonar de 28 mm de diámetro. Cámaras cardiacas de tamaño conservado, con relación VD/VI < 1. Grandes vasos mediastínicos sin alteraciones. No se observan linfonodos mediastínicos aumentados de tamaño. No se observa derrame pleural ni pericárdico. Árbol traqueo-bronquial principal permeable. Pulmones adecuadamente insuflados, no se observan focos de condensación ni nódulos mayores a 6 mm. Bronquiectasias cilíndricas del lóbulo inferior izquierdo y língula, sin cambios respecto estudio previo. Atelectasia cicatricial en el lóbulo superior y del segmento superior del lóbulo inferior izquierdos, asociadas a bronquiectasias quísticas, sin cambios. Pequeños nódulos centrolobulillares periféricos del lóbulo superior e inferior izquierdo, sin variaciones. Ese porción de la cifosis dorsal, con cambios degenerativos. Hernia hiatal por deslizamiento del fondo gástrico, sin cambios. Pequeños quistes hepáticos y renal derecho en los segmentos visualizados. Divertículos de colon transverso, sin signos de complicación. Resto del estudio sin cambios significativos respecto al examen previo.
Impresión: Examen negativo para TEP. Atelectasia cicatricial del lóbulo superior y del segmento superior del lóbulo inferior izquierdos, de aspecto secuelar que puede ser tuberculoso, sin cambios. Hernia hiatal por deslizamiento, sin cambios. Divertículos de colon sin signos de complicación.